Tomografía computada de tórax
Hallazgos: Ascenso del hemidiafragma derecho. Árbol traqueo-bronquial principal permeable. Atelectasias de segmentos basales derechos y atelectasias segmentarias basal posterior izquierda. No se observa focos de condensación ni nódulos sospechosos. Leve derrame pleural bilateral mayor a derecha, de menor magnitud que en tomografía previa de abdomen. Pericardio sin alteraciones. Corazón de tamaño normal. Grandes vasos mediastínicos de trayecto y calibre normales. No se observa linfonodos mediastínicos ni hiliares aumentados de tamaño. Linfonodos axilares bilaterales levemente aumentados de tamaño. Esqueleto torácico sin lesiones destructivas ni infiltrativas evidentes.
Impresión diagnóstica: Atelectasias bibasales. Derrame pleural bilateral de leve cuantía, a mayor derecha, de menor magnitud.